TC de tórax

Hallazgos:
Árbol traqueo-bronquial principal permeable. Escasas secreciones traqueales. Ha disminuido de tamaño la condensación del lóbulo inferior izquierdo en aproximadamente un 50%, permaneciendo aún un foco en el segmento superior del LII y, en menor medida, en el segmento basal posterior, con algunas bronquiectasias en su interior. Enfisema centrolobulillar y paraseptal severo bilateral. Pequeños nódulos pulmonares bilaterales, destacando a derecha en el segmento basal posterior, un nódulo que mide 4 mm (Imagen 199) y a izquierda en el segmento lingular, otro que mide 7 mm (Imagen 208), sin variaciones de tamaño. No han aparecido nuevos nódulos. Superficies pleurales y pericardio sin alteraciones. Derrame pleural laminar basal izquierdo. Corazón de tamaño normal. Grandes vasos mediastínicos de calibre y trayecto normales. Linfonodos mediastínicos de hasta 10 mm. Esqueleto torácico sin lesiones traumáticas ni infiltrativas evidentes.

Impresión:
Regresión parcial del foco neumónico del LII. Nódulos pulmonares bilaterales, de naturaleza indeterminada, estables. Enfisema pulmonar severo.